TC de tórax

Hallazgos:
Tráquea y bronquios principales permeables. Atelectasia parcial de los lóbulos inferiores, mayor a derecha. Moderado derrame pleural derecho, con contornos convexos y leve derrame pleural izquierdo. Engrosamiento septal y del intersticio axial bilateral. Pequeños nódulos pulmonares bilaterales de hasta 4 mm. Tenue opacidad irregular pulmonar en la periferia del segmento posterior del lóbulo superior derecho, inespecífica. No se observa neumotórax. Grandes vasos mediastínicos de trayecto y calibre conservados, con algunas placas de ateroma parietales aórticas. Corazón levemente aumentado de tamaño. Linfonodos mediastínicos de tamaño normal. Barras y tornillos de fijación en cuerpos vertebrales T9 y T10, que producen artefacto de endurecimiento del haz, lo que degrada la calidad de la imagen. Aumento de volumen y discreto realce tras la administración de medio de contraste de las partes blandas adyacentes a la articulación esternoclavicular izquierda, con un componente superficial hacia su aspecto anterosuperior, que abomba los planos suprayacentes y un componente mediastínico dado por colección líquida en mediastino anterior de aproximadamente 31 x 20 x 25 mm, que impresiona comunicada con el espacio articular esternoclavicular. No se identifica categóricos fenómenos erosivos asociados. Pequeñas calcificaciones en la porción declive de la vesícula biliar que pueden corresponder a cálculos.

Impresión diagnóstica:
Proceso inflamatorio de articulación esternoclavicular izquierda con componente superficial de partes blandas y pequeña colección en mediastino anterior, posiblemente en contexto de artritis séptica. Derrame pleural bilateral, de mayor cuantía, tabicado a derecha, asociado a atelectasia pasiva de los lóbulos inferiores. Pequeños nódulos pulmonares bilaterales de naturaleza indeterminada. Probable colelitiasis.